Informe de TC de tórax
Hallazgos: Árbol traqueo bronquial principal permeable. Engrosamiento bilateral de las paredes bronquiales. Bronquiectasias cilíndricas aisladas en el lóbulo medio. Extenso enfisema paraseptal bilateral, con múltiples bulas, especialmente en lóbulos inferiores. Algunas presentan nivel hidroaéreo en el lóbulo inferior derecho. Opacidades pulmonares en vidrio esmerilado difuso bilateral, mayores a derecha, asociadas a densidades nodulares mal definidas centrolobulillares en vidrio esmerilado principalmente en el lóbulo superior derecho. Focos de relleno alveolar en los lóbulos inferiores. Opacidad nodular sólida de límites poco definidos, ubicada en el segmento apicoposterior del lóbulo superior izquierdo, asociada a leve retracción de la pleura apical y de la cisura mayor, que mide aproximadamente 23 mm en su eje mayor en el plano axial. Superficies pleurales y pericardio sin alteraciones. Corazón de tamaño normal. Extensas calcificaciones en arterias coronarias. Tronco de la arteria pulmonar mide 36 mm. Aorta con calcificaciones en su pared. No se observan linfonodos mediastínicos mayores de 10 mm.
Impresión: Enfisema buloso severo asociado a signos de infección multifocal sobreagregada. Opacidad nodular sólida en el lóbulo superior izquierdo, que pudiera ser de origen inflamatorio o neoplásico. Se sugiere controlar. Dilatación de la arteria pulmonar sugerente de hipertensión pulmonar. Ateromatosis aórtica y coronaria.